Hallazgos:
Campos pulmonares con enfisema paraseptal y centrolobulillar, con algunas bulas de hasta 4 cm de los lóbulos superiores. No se observa focos de condensación ni nódulos pulmonares sospechosos. Pequeño linfonodo paracisural derecho de 7 mm. Área focal de opacidad en vidrio esmerilado en el lóbulo medio segmento medial, adyacente a áreas de enfisema paraseptal. Linfonodos mediastínicos de tamaño normal,. Grandes vasos mediastínicos de calibre normal, con algunas placas calcificadas de ateroma en el arco aórtico. Corazón de tamaño normal, sin derrame pericárdico. Calcificaciones en arterias coronarias. Superficies pleurales y pericardio sin alteraciones. Árbol traqueo-bronquial principal permeable. Engrosamiento difuso de paredes bronquiales, especialmente en lóbulos superiores. Esqueleto torácico sin lesiones traumáticas ni infiltrativas evidentes. Pequeña hernia hiatal por deslizamiento.

Impresión:
Enfisema pulmonar moderado. Ateromatosis coronaria. Pequeña hernia hiatal por deslizamiento.